TC de tórax
Descripción de hallazgos: Se logra adecuada opacificación de arteria pulmonar y sus ramas segmentarias.No se observan defectos de llene luminales sugerentes de trombos. Arteria pulmonar de calibre normal, mide 24 mm a nivel de la bifurcación. Cámaras cardiacas de tamaño conservado, sin desviación septal y relación VD/VI menor a 1. Grandes vasos mediastínicos de trayecto y calibre normales. Como variante de la normalidad, se identifica origen aórtico de la arteria vertebral izquierda. Placas de ateroma calcificadas aórticas y coronarias. Árbol tráqueo-bronquial principal permeable. Pulmones hipoinsuflados, sin imágenes de condensación. En la periferia del segmento basal anterior del lóbulo inferior derecho, se observa formación nodular densa de 18 mm, espiculado, asociado a atelectasias subsegmentarias. No se observa derrame pleural ni neumotórax. No se evidencia linfonodos mediastínicos aumentados de tamaño. Nódulo hipodenso de 6 mm en el lóbulo tiroideo izquierdo.
Impresión diagnóstica: Examen sin evidencias de tromboembolismo pulmonar. Nódulo pulmonar del lóbulo inferior derecho de aspecto sospecho. Ateromatosis calcica de la aorta y ramas principales. Nódulo tiroideo izquierdo.